TC de tórax
Hallazgos: Examen técnicamente adecuado, con buena opacificación de la arteria pulmonar y sus ramas. No se observan defectos de llene en el árbol arterial pulmonar compatibles con trombos. Tronco de la arteria pulmonar de 23 mm de diámetro. Resto de los grandes vasos mediastínicos de calibre normal. Leve ateromatosis parcialmente calcificada de la aorta, coronarias y vasos supraaórticos. Cámaras cardiacas de tamaño conservado, con relación VD/VI < 1. No se observan adenopatías mediastínicas. Vía aérea central permeable. Focos parcheados de vidrio esmerilado en todos los lóbulos pulmonares de predominio periférico y en lóbulos inferiores. Escasos focos de condensación periférico en lóbulos inferiores No se identifica derrame pleural ni neumotórax. Esqueleto torácico sin lesiones. Lesión de aspecto quístico renal de 25 mm a derecha.
Impresión: Examen sin evidencias de tromboembolismo pulmonar. Neumonía multifocal con patrón altamente sugerente COVID 19. Ateromatosis aórtica, coronaria y vasos supraaórticos.